TOMOGRAFÍA COMPUTADA DE TÓRAX
HALLAZGOS: Tráquea permeable, de calibre normal. Se observa un tumor endoluminal en el bronquio para el lóbulo inferior derecho, posterior a la emergencia del bronquio para el lóbulo medio, con una pequeña calcificación en su espesor, que mide 14 mm y determina atelectasia parcial de los segmentos basal posterior y lateral derechos. Además, se observan múltiples focos de impactación mucosa en todos los segmentos basales derechos. Condensación basal derecha periférica. Enfisema centrolobulillar y paraseptal predominantemente en lóbulos superiores. Nódulo de 5 mm en el lóbulo medio. Nódulos de 3 mm o menos en el pulmón izquierdo. Leve derrame pleural derecho Grandes vasos de trayecto normal. La aorta ascendente mide 34 mm y la descendente 25 mm. Se observan calcificaciones parietales aórticas. El tronco de la arteria pulmonar mide 25 mm. Corazón de tamaño normal. Pericardio sin alteraciones. Se identifican linfonodos hiliares, paratraqueales superiores e inferiores derechas, subcarinales levemente aumentados de tamaño. También algunos linfonodos prevasculares y paraesofágicos menores a 10mm. Pequeña lesión lítica en la cabeza humeral izquierda que puede corresponder a un ganglión intraóseo. Pequeño adenoma suprarrenal izquierdo.
IMPRESIÓN: Tumor endoluminal en el bronquio para el lóbulo inferior derecho, con atelectasia parcial de sus segmentos y signos de impactación mucosa de la vía aérea. Nódulos pulmonares en lóbulo superior y medio derecho de naturaleza indeterminada. Linfonodos mediastínicos o hiliares derechos aumentados de tamaño. Derrame pleural derecho Enfisema pulmonar Ateroesclerosis aortica.